Tomografía computada de tórax
Hallazgos: Vía aérea principal permeable. Atelectasia lineal lingular. No se observa imágenes de condensación ni nódulos pulmonares sospechosos. Superficies pleurales y pericardio sin alteraciones. Grandes vasos mediastínicos de calibre conservado. Leve dilatación del tronco de arteria pulmonar, que mide 32 mm de diámetro. Corazón de tamaño normal. No se identifica adenopatías mediastínicas aumentadas de tamaño. No se observa lesiones óseas infiltrativas ni destructivas. Nódulo suprarrenal izquierdo de 20 mm, con características de adenoma. Aumento de tamaño y hepático, especialmente el lóbulo izquierdo asociado a disminución de la densidad en forma difusa.
Impresión: Dilatación leve del tronco de arteria pulmonar. Adenoma suprarrenal izquierdo. Esteatosis hepática difusa y hepatomegalia.